TC DE TÓRAX

HALLAZGOS:
Estenosis focal circunferencial y simétrica a nivel de la laringe, sobre el cartílago cricoides, de aproximadamente 2 cm de extensión y que determina un lumen puntiforme. La traquea y el árbol bronquial se observa permeables y de calibre normal. Grandes vasos mediastínicos de trayecto y calibre normal. Pulmones bien insuflados, sin imágenes de condensación ni nódulos. No se observa derrame pleural. No se observa linfonodos mediastínicos aumentados de tamaño. Corazón de tamaño normal. Lesión osteolítica de bordes escleróticas de aspecto no agresivo en T10 compatible con un hemangioma. Cambios degenerativos de columna dorsal.

IMPRESIÓN:
Estenosis critica a nivel laringeo. Traquea permeable, de calibre normal.